TC de tórax
Hallazgos: Tráquea y bronquios principales permeables. No han aparecido focos de condensación pulmonar ni nódulos pulmonares sospechosos. Pleura y pericardio sin alteraciones. Corazón de tamaño normal. Grandes vasos mediastínicos de calibre normal. Mínima ateromatosis aórtica. El linfonodo paracardíaco derecho ha aumentado levemente de tamaño, mide 6 mm (previamente 5 mm). Linfonodo mamario interno derecho, sin cambios. Las adenopatías axilares no han variado en tamaño ni número. Hernia hiatal por deslizamiento. Reservorio de quimioterapia pectoral derecho con extremo distal en vena cava superior. No se observa lesiones óseas de aspecto agresivo.
Impresión: No han aparecido nódulos pulmonares sospechosos. Adenopatías axilares sin variaciones.